Informe de TC de tórax
Hallazgos: Dilatación aneurismática de la aorta tóraco-abdominal descrito en el examen previo con una prótesis tóraco-abdominal con su extremo proximal caudal a la emergencia de la arteria subclavia izquierda y su extremo caudal a 25mm de la arteria mesentérica inferior con extravasación de contraste en el saco. Se observa una estenosis próxima al origen de la arteria subclavia izquierda de entre 80 y 90%que permite un paso filiforme del medio de contraste. No se observan defectos de llene en el árbol arterial pulmonar compatibles con trombos. Tronco de la arteria pulmonar de 23 mm de diámetro. Cámaras cardiacas de tamaño conservado, con relación VD/VI < 1. No se observan linfonodos mediastínicos aumentados de tamaño. Pericardio sin alteraciones. Derrame pleural bilateral mayora a izquierda asociado a atelectasia casi completa del lóbulo inferior izquierdo y parcial del lóbulo inferior derecho. Árbol traqueo-bronquial principal permeable, con secreciones en el bronquio fuente derecho. Esqueleto torácico sin lesiones traumáticas ni infiltrativas evidentes. Catéter yugular derecho con su extremo en el tronquo venoso braquiocefálico.
Impresión diagnóstica: Dilatación aneurismática de la aorta tóraco-abdominal con una prótesis tóraco-abdominal. Estenosis próxima al origen de la arteria subclavia izquierda de un 80-90%. Derrame pleural bilateral mayora a izquierda. Atelectasia casi completa del lóbulo inferior izquierdo y parcial del lóbulo inferior derecho.